TC de tórax

Descripción de hallazgos:
En las regiones superiores de ambos pulmones se observa enfisema paraseptal con bulas de hasta 2 cm. de diámetro. Banda atelectásica en el lóbulo medio y en la língula. En el segmento anteromedial del lóbulo inferior izquierdo se observa un nódulo de 5 mm. y en el segmento lateral de este mismo lóbulo nódulo de 7 mm., este último con una pequeña calcificaciones excéntrica. Superficies pleurales normales. Grandes vasos de configuración y calibre conservado. Corazón de tamaño normal. No se observa linfonodos hiliares o mediastínicos aumentados de tamaño.

Impresión diagnóstica:
Nódulos pulmonares en el lóbulo inferior izquierdo de aspecto tomográfico indeterminado. Se sugiere controlar. Enfisema pulmonar.